Informe de TC de tórax
Hallazgos: Árbol tráqueo-bronquial principal permeable. Grandes vasos mediastínicos de trayecto y calibre normal. Via venosa subclavia derecha, con extremo distal en vena cava superior. Se observa condensación del segmento basal posterior y lateral del lóbulo inferior izquierdo, con broncograma aéreo. Bandas atelectásicas basales derechas. No se observa derrame pleural. No se observa linfonodos mediastínicos aumentados de tamaño. Corazón de tamaño normal.
Impresión: Condensación del segmento posterior y lateral basal izquierdo, de aspecto neumónico. Bandas atelectásicas basales derechas.